TC de tórax
Antecedentes EPOC e insuficiencia cardíaca descompensada. Derrame pleural de predominio derecho. Se dispone de TC de del 14-10-2014. Hallazgos. Vía aérea principal permeable. Leve cantidad de secreciones en la tráquea. Engrosamiento difuso de la pared bronquial. Atelectasia de los segmentos basales del lóbulo inferior derecho y en banda en el lóbulo medio, lóbulo inferior izquierdo y língula. No se observan focos de condensación ni nódulos pulmonares mayores de 5 mm de diámetro. No se logra visualizar nódulo descrito en estudio previo debido a la atelectasia. Enfisema centrolobulillar moderado bilateral de predominio en lóbulos superiores. Corazón de tamaño normal. Pericardio fino. Cambios de cirugía de revascularización miocárdica. Leve derrame pleural derecho. Grandes vasos mediastínicos de calibre conservado. Ateromatosis aórtica y coronaria difusa, con algunas placas ulceradas arco y aorta descendente, destacando placas hipodensas que comprometen más de 50% de calibre del lumen en la aorta infrarrenal. No se observa linfonodos mediastínicos aumentados de tamaño. Espondilosis dorsal y alambres de esternotomia continuos. No se observan lesiones óseas traumáticas ni destructivas en el esqueleto torácico. Glándula tiroides aumentada tamaño. Pequeña hernia hiatal por deslizamiento. En los segmentos visibles del abdomen destaca lesión focal hepática hipodensa de 8 mm en el segmento VI, similar a previo. Riñón derecho con quiste de 70 mm de diámetro aproximadamente.
Impresión diagnóstica: Enfisema pulmonar moderado. Leve derrame pleural derecho. Ateromatosis aórtico-coronaria difusa, con placas ulceradas. Bocio difuso. Pequeña hernia hiatal.